TC de tórax

Hallazgos:
En forma incidental se observa ocupación parcial del lúmen de la vena yugular interna derecha y del tronco venoso derecho por material hipodenso compatible con trombo. Árbol traqueo bronquial principal permeable. En ambos campos pulmonares se ve áreas de condensación periféricas en los lóbulos superiores, y atelectasia pasiva de lóbulos inferiores, en relación a derrame pleural masivo bilateral, en el cual no se demuestra realce ni nódulos pleurales. La aorta y la arteria pulmonar de calibre normal. Corazón de tamaño normal. No observo engrosamiento ni derrame pericárdico. No observo neumotórax. El esófago torácico mantiene características normales. No se demostró adenopatías mediastínicas. Aumento difuso de la densidad del tejido adiposo mediastínico celular subcutáneo, compatible con edema generalizado.

Impresión:
Derrame pleural masivo bilateral. Trombosis parcial de vena yugular interna derecha extendida hacia tronco venoso derecho. Atelectasia de lóbulos inferiores. Focos de condensación periféricos en lóbulos superiores, con estas limitaciones no se reconoce nódulos pulmonares.